TOMOGRAFÍA COMPUTADA DE TÓRAX
DESCRIPCIÓN DE HALLAZGOS: Pulmones hipoinsuflados. En ambos se observan algunas áreas de atenuación en vidrio esmerilado que posiblemente corresponden solo a fenómenos hipoventilatorios. En el segmento posterior del lóbulo superior derecho se identifica un nódulo periférico de 5.7 mm. de diámetro, con atenuación en vidrio esmerilado. En el lóbulo superior izquierdo, segmento ápico posterior se identifican bandas densas irregulares con algunos nódulos calcificaciones en su espesor de aspecto cicatricial. En el segmento superior del lóbulo inferior izquierdo se identifica opacidad triangular de 6 mm. de diámetro con aspecto de lesión secuelar. El árbol tráqueo bronquial principal se observa permeable. Las estructuras vasculares mediastínicas no presentan alteraciones. Tronco de la arteria pulmonar de calibre normal. No se identifica linfonodos mediastínicos aumentados de tamaño. No se observa derrame pleural.
IMPRESIÓN: Lesiones fibroretráctiles en el lóbulo superior izquierdo, posiblemente secuelas de tuberculosis. Nódulo calcificado y nódulo poligonal de aspecto benigno en el pulmón izquierdo. Nódulo de naturaleza indeterminada en el lóbulo superior derecho.